TC DE TÓRAX

DESCRIPCIÓN DE HALLAZGOS:
Pequeño engrosamiento nodular de 5 mm. en la pared traqueal a la altura dle cayado aórtico que no era visible en exámenes previos. Bronquios principales permeables y de calibre normal. Al comparar con exámenes previos han disminuido significativamente las alteraciones del parénquima visibles en los lóbulos inferiores. Actualmente se observan pequeñas opacidades nodulares en el segmento posterior del lóbulo inferior derecho y opacidades lineales en el segmento posterior y lateral del lóbulo inferior izquierdo. No se aprecian focos de condensación. Ha aparecido un pequeño nódulo no mayor de 3 mm. en el segmento superior del lóbulo inferior derecho. No se observan otros nódulos. Grandes vasos de configuración y calibre normal. No se observa linfonodos hiliares o mediastínicos aumentados de tamaño. Corazón de tamaño normal.

IMPRESIÓN:
Control enfermedad Wegener. Regresión casi completa de las alteraciones visualizadas en exámenes previos. Aparición de un pequeño nódulo pulmonar en lóbulo inferior derecho y un engrosamiento nodular de la traquea. No se observan otros hallazgos.